TC de tórax

Antecedentes:
Falla hepática aguda mediante.

Descripción de hallazgos:
Artefactos de movimiento que limitan la evaluación. Tráquea y bronquios permeables. No se observan focos de condensación o nódulos mayores de 5 mm. Superficies pleurales normales. Corazón y grandes vasos de aspecto tomográfico conservado. Sonda enteral avanzada al lumen gástrico. Linfonodos hiliares y mediastínicos de tamaño normal. Estructura ósea sin lesiones destructivas o infiltrativas.

Impresión:
Examen sin hallazgos significativos.